Informe de TC de tórax

Hallazgos:
Adecuado contraste a nivel de arteria pulmonar. Arteria pulmonar y sus ramas lobares y segmentarias permeables, de calibre y trayecto conservados, sin imágenes intraluminales sugerentes de trombos. Aorta de trayecto y calibre normales. Cavidades cardíacas de características habituales. No observo linfonodos mediastinicos aumentados de tamaño. Tráquea y bronquios principales permeables. Pequeñas bandas atelectásicas bibasal, Resto de los pulmones no presentan focos de condensación. Nódulo no calcificado de 4 mm en el segmento apical del lóbulo superior derecho.

Impresión:
Exámen sin signos actuales de TEP hasta ramas segmentarias. Nódulo apical derecho de naturaleza indeterminada, controlar.